Hallazgos: Tubo de drenaje pleural cercano al ápice del hemitórax derecho. No se observa neumotórax en este control. Condensación en el lóbulo inferior derecho y leve derrame pleural. En ambas regiones apicales se observan pequeñas bulas, a derecha de hasta 1 cm y a izquierda de 1.3 cm. No se observan nódulos pulmonares. Grandes vasos de configuración y calibre conservado. Corazón de tamaño normal. No se observan linfonodos hiliares o mediastínicos aumentados de tamaño.
Impresión: Neumotórax espontáneo en tratamiento. Pequeñas bulas apicales bilaterales. Leve derrame pleural y condensación basal derecha.